Informe de TC de tórax

Descripción de hallazgos:
Aorta torácica de calibre y trayecto conservados en todos sus segmentos. No se observan dilataciones aneurismáticas ni flaps de disección. Ateromatosis calcificada de la aorta torácica y de sus ramas coronarias. Tronco de la arteria pulmonar de 29 mm de diámetro. Corazón de tamaño normal. No se observa derrame pericárdico Linfonodos mediastínicos de tamaño normal. No se observa derrame pleural. Árbol traqueo-bronquial principal permeable. Nódulo solido con calcificación central de 11 mm en el segmento superior del LII Bandas atelectásicas subsegmentarias bibasales. Enfisema paraseptal y centrolobulillar. Nódulos tiroideos bilaterales, el mayor de 20 mm. Esqueleto torácico sin lesiones óseas destructivas.

Impresión diagnóstica:
Nódulo pulmonar calcificado de aspecto benigno. Enfisema pulmonar, mayor a derecha. Ateromatosis calcificada aortocoronaria. Nódulos tiroideos bilaterales. Se sugiere complementar con ecografía.